HALLAZGOS: Vía aérea principal permeable. Leve enfisema paraseptal. No se observan focos de condensación ni nódulos sospechosos. No se identifica atrapamiento aéreo significativo en fase espirativa. Tenues opacidades en vidrio esmerilado bilaterales de distribución subpleural, mayor en las regiones posteriores, y basal. Bandas atelectásicas en los lóbulos inferiores y língula. No se observa derrame pleural ni pericárdico. Grandes vasos mediastínicos permeables, de calibre normal. Ateromatosis aórtica y de vasos supraaórticos. Corazón de tamaño normal. No se observan linfonodos mayores de 10 mm. No se identifican lesiones óseas de aspecto agresivo. Quiste hepático simple en el segmento VII de 13 mm. Granulomas esplénicos calcificados de hasta 3 mm. Lesión quística renal izquierda en el tercio superior de 23 mm.
IMPRESIÓN: Alteración pulmonar intersticial de limitada extensión, sin caracteres de fibrosis. Mínimo enfisema pulmonar. Ateromatosis aórtica y de vasos supraaórticos.